Informe de TC de tórax
Hallazgos: Vía aérea principal permeable. No se observan imágenes de condensación. Nódulos pulmonares bilaterales de hasta 4 mm, la mayoría periféricos. Atelectasia subsegmentaria en segmento medial del lóbulo medio. No se observa derrame pleural ni neumotórax. Grandes vasos mediastínicos de trayecto y calibre normales. Corazón de tamaño normal. Linfonodos mediastínicos e hiliares de tamaño normal.
Impresión: Pequeños nódulos pulmonares bilaterales sin cambios al comparar con estudios previos.